TC de tórax
Hallazgos: Tráquea y vía aérea principal permeables. Pulmones de volumen adecuado, sin imágenes de condensación. Nódulos del segmento anterior del LSD y del segmento basal lateral de LID, sin cambios (imagen 60, 98). Supericies pleurales y pericardio sin alteraciones. No se aprecia derrame pleural. Corazón de tamaño normal. Leves calcificaciones coronarias. Grandes vasos mediastínicos de trayecto y calibre normales. Placas parietales calcificadas de la aorta y vasos supraaórticos. Linfonodos mediastínicos de tamaño normal. Esqueleto torácico sin lesiones óseas traumáticas ni infiltrativas. Nódulo suprarrenal izquierdo, sin cambios.
Impresión: Nódulos sólidos pulmonares derechos, sin cambios.